TOMOGRAFÍA COMPUTADA DE TÓRAX
DESCRIPCIÓN DE HALLAZGOS: Examen limitado por artefacto de movimiento. Se ha instalado un tubo pleural en el aspecto superior y lateral de la cavidad pleural derecha. Tubo endotraqueal con extremo distal a 40 mm sobre la carina. Árbol traqueo bronquial principal permeable. Extenso foco de condensación que compromete todos los segmentos del campo pulmonar izquierdo, observando leve regresión de la ocupación del espacio aéreo en língula y en lóbulo inferior izquierdo. En el pulmón derecho persisten los focos de condensación en los segmentos basales del lóbulo inferior derecho, pequeños focos de condensación y nódulos centrolobulillares en el segmento posterior del lóbulo superior derecho y lóbulo medio. Comparativamente con estudio previo existe leve disminución de densidad de las múltiples opacidades nodulares en lóbulo medio. No se identifica derrame pleural Grandes vasos mediastínicos de calibre normal. Corazón de tamaño normal. Pericardio sin derrame. Adenopatías en grupos subaórtico, paratraqueal inferior derecho, subcarinal e hiliar derecho, sin cambios. No se observan lesiones óseas agresivas. Catéter yugular derecho con extremo en vena braquiocefálica derecha y un segundo catéter yugular derecho de doble lumen en vena cava superior. Vía venosa central izquierda con extremo distal en unión cavo atrial. Sonda enteral cursando por esófago.
IMPRESIÓN: Persisten los extensos focos de condensación multifocal, con algunas áreas de regresión parcial. Resto sin cambios significativos.